Informe de TC de tórax
Descripción de hallazgos: Árbol traqueo-bronquial principal permeable. No se observa imágenes de condensación. Nódulos pulmonares conocidos en el lóbulo superior izquierdo, sin cambios significativos respecto estudio previo (imágenes 115 y 137). Aparición de un pequeño nódulo en vidrio esmerilado de 3 mm en la língula (imagen 152). Leve enfisema paraseptal y trazas de centroacinar. Leve cantidad de retículo en región posterior del lóbulo inferior derecho. No se observa derrame pleural ni pericárdico. Corazón de tamaño normal. Grandes vasos mediastínicos de calibre y trayecto conservados. No se observan linfonodos mediastínicos aumentado de tamaño. Pequeño linfonodo de 3 mm en la cadena mamaria derecha, sin cambios significativos. Esqueleto torácico sin lesiones óseas traumáticas ni infiltrativas. Reservorio de quimioterapia subcutáneo pectoral derecho, con extremo distal en unión cavo atrial.
Impresión: Nódulos pulmonares conocidos, sin cambios. Aparición de nódulo en vidrio esmerilado, inespecífico. Enfisema pulmonar leve.